Tomografía computada de tórax
Hallazgos: Examen técnicamente adecuado, con buena opacificación de la arteria pulmonar y sus ramas. No se observan defectos de llene en el árbol arterial pulmonar compatibles con trombos. Tronco de la arteria pulmonar de 31 mm de diámetro. Corazón de tamaño aumentado forma global, con una relación VD/VI < 1. Placas ateromatosas calcificadas en el arco aórtico y en la aorta descendente. Resto de grandes vasos mediastínicos sin alteraciones. No se observan linfonodos mediastínicos aumentados de tamaño. Derrame pleural bilateral, moderado a derecha y leve a izquierda. Árbol traqueo-bronquial principal permeable. No se observa focos de condensación. Atelectasia segmentaria del segmento lateral del lóbulo medio. Bandas atelectásicas bilaterales. Engrosamiento peribroncovascular de predomino las bases y perihiliar, lo que traduce de congestión pulmonar. Esqueleto torácico sin lesiones traumáticas ni infiltrativas evidentes.
Impresión: Examen sin evidencias de tromboembolismo pulmonar. Engrosamiento peribroncovascular bilateral, como marcador de congestión pulmonar. Derrame pleural bilateral. Cardiomegalia. Ateromatosis aórtica.